Informe de TC de tórax

Hallazgos:
Arteria pulmonar y sus ramas de calibre normal, permeables. No observo imagen de tromboembolismo pulmonar. Aorta torácica de calibre normal, con ateroma parietal leve parcialmente calcificado. Calcificación leve de las arterias coronarias. Corazón de tamaño global conservado, mínima calcificación de anillo mitral. No hay adenopatías mediastínicas. Superficies pleurales, pericardio sin alteraciones. Árbol traqueobronquial principal permeable, pulmones poco insuflados con escasas opacidades agrupadas centrolobulillares en el lóbulo superior derecho sugerente de bronquiolitis.

Impresión:
Examen negativo para tromboembolismo pulmonar. Calcificación ateromatosa leve aórtica y coronaria. Focos de bronquiolitis lóbulo superior derecho.